Informe de TC de tórax
Descripción de hallazgos: Se logra adecuada opacificación de la arteria pulmonar y de sus ramas principales, no identificando defectos de llene sugerentes de trombo embolismo pulmonar. Corazón de tamaño normal, con adecuada relación de las cámaras ventriculares. Tronco de la arteria pulmonar de calibre normal, mide 27 mm. No se observa derrame pericárdico. Superficies pleurales sin alteraciones. Aorta torácica de calibre normal. Cánula de traqueostomía en posicionada. Tráquea distal a la cánula y bronquios principales derechos. Algunas secreciones en tráquea distal e imágenes de ocupación mucosa de los bronquios lobar y segmentarios para el lóbulo inferior izquierdo, determinando atelectasia - condensación completa del lóbulo inferior. No se identifican otros focos de condensación. No se aprecian nódulos pulmonares mayores de 5 mm. Opacidades parenquimatosas apicales bilaterales de aspecto cicatricial y atelectasias en banda en lóbulo inferior derecho. No identifico adenopatías mediastínicas. Esqueleto torácico sin lesiones de agresivas. Nódulo tiroideo derecho de 15 mm, con calcificaciones periféricas. Sonda enteral avanzada al abdomen. Vía venosa subclavia izquierda con extremo distal en vena superior
Impresión: Estudios sin evidencia de trombo embolismo pulmonar. Imagen de ocupación mucosa del bronquio para el lóbulo inferior izquierdo, con atelectasia lobar. Nódulo tiroideo derecho. Considerar caracterizar con ecografía una vez resuelto el cuadro actual.